TC de tórax

Descripción de hallazgos:
Examen técnicamente adecuado, con buena opacificación de la arteria pulmonar y sus ramas. Se observa defecto de llene central en arterias subsegmentarias basales del segmento posterior, medial , lateral del lóbulo inferior derecho, también del segmento lateral del lóbulo medio. Tronco de la arteria pulmonar mide 27mm. Cámaras cardiacas de tamaño conservado, con relación VD/VI < 1. Grandes vasos mediastínicos de disposición normal. Se identifica una imagen focal en vidrio esmerilado basal izquierda, inespecífica. Múltiples atelectasias subsegmentarias basales izquierdas No se observan linfonodos mediastínicos aumentados de tamaño. No hay derrame pericárdico ni pleural. Cambios degenerativos de la columna dorso-lumbar.

Impresión diagnóstica:
Hallazgos compatibles con tromboembolismo pulmonar de aspecto reciente que compromete ramas subsegmentarias de lóbulos inferior derecho y medio. Múltiples focos en vidrio esmerilado, inespecíficos. Atelectasias subsegmentarias basales izquierdas